TC DE TÓRAX

DESCRIPCIÓN DE HALLAZGOS:
Árbol traqueo-bronquial principal permeable. Foco de condensación en el segmento basal posterior del lóbulo inferior derecho. No se observan nódulos pulmonares. Pleura sin alteraciones. Corazón de tamaño normal. Pericardio sin alteraciones. Grandes vasos mediastínicos de trayecto y calibre normales. Adenopatías hiliares derechas y subcarinales de hasta 15 mm. Esqueleto torácico sin lesiones traumáticas ni infiltrativas evidentes.

IMPRESIÓN:
Foco de condensación basal posterior del lóbulo inferior derecho. Adenopatías hiliares derechas y subcarinales.